Tomografía computada de tórax

Hallazgos:
Tráquea y bronquios permeables. Engrosamiento bronquial bilateral. Leve disminución de volumen del lóbulo medio. Bronquiectasias cilíndricas y varicosas en el lóbulo inferior derecho asociado a disminución de la vascularización para este lóbulo. No se observan nódulos pulmonares. La opacidad focal visible en radiografía de tórax corresponde a importante proliferación ósea en los cuerpos vertebrales y formación de puentes óseos. Grandes vasos de configuración y calibre conservado. Corazón de tamaño normal. Disminución de tamaño de la arteria para el lóbulo inferior derecho. Linfonodos mediastínicos sin alteración. Aspecto heterogéneo de la glándula tiroides que puede estar en el contexto de una tiroiditis.

Impresión:
Enfermedad degenerativa de columna dorsal que es responsable de la opacidad focal visible en radiografía. Bronquiectasias en el lóbulo inferior derecho. Atelectasia parcial del lóbulo medio.